TOMOGRAFÍA COMPUTADA DE TÓRAX
ANTECEDENTES CLÍNICOS: Derrame pleuropericárdico en estudio. Árbol traqueobronquial principal permeable. Nódulo sólido menor a 3 mm en segmento lateral del lóbulo medio (imagen 190). Atelectasia subsegmentaria en lingula y lóbulo medio. Derrame pleural moderado bilateral, mayor a izquierda, provocando atelectasia pasiva del parénquima pulmonar adyacente. Tronco de la arteria pulmonar levemente dilatado ( 33 mm). Camaras cardiacas de tamaño normal. Moderado derrame pericárdico. Aorta y vasos supraaórticos de calibre normal, con algunas placas ateromatosas parcialmente calcificadas de la aorta y troncos supraaórticos. Dispositivo marcapasos subcutáneo pectoral izquierdo cuyos electrodos se localizan en aurícula y ventrículo derechos. No se identifican adenopatías mediastínicas. Osteopenia. Acuñamiento anterior del cuerpo vertebral de T7,
IMPRESIÓN: Derrame pericárdico y pleural bilateral. Dilatación del tronco de la arteria pulmonar. Pequeño nodulo pulmonar de naturaleza indeterminada. Osteopenia y fractura compresiva de vértebra dorsal T7